TC de tórax

Hallazgos:
Vía aérea principal permeable. No se observan focos de condensación. Fenómenos atelectásicos en lóbulos inferiores, língula y lóbulo medio. Enfisema paraseptal bilateral moderado. Tenue patrón de atenuación en mosaico pulmonar bilateral, con menor número de estructuras vasculares en las áreas de menor densidad. Nódulos pulmonares bilaterales, de forma irregular, los de mayor tamaño de 7 mm. paracisural izquierdo y de 6 mm. en segmento apical del lóbulo superior derecho. No se observa derrame pleural. Grandes vasos mediastínicos de calibre conservado. Como variante la arteria vertebral izquierda se origina del arco aórtico. Corazón de tamaño normal. Algunos linfonodos pre-vasculares y paratraqueales inferiores derechos menores de 10 mm. Linfonodos paraaórticos derechos y retro-crurales de hasta 5 mm. Pequeñas hernias diafragmáticas posteriores con contenido adiposo y pequeña hernia hiatal por deslizamiento. Imágenes nodulares hipodensas tiroideas, la mayor de 12 mm. en el istmo. Lesión lítica que compromete en más de un 50% el cuerpo vertebral T3 y otras lesiones de similares de menor tamaño vertebrales y en esternon.

Impresión:
Nódulos pulmonares bilaterales de naturaleza indeterminada. Linfonodos paraaórticos derechos y retrocrurales levemente aumentados de tamaño. Nódulos tiroídeos. Lesiones líticas oseas compatibles con implantes secundarios.